TC DE TÓRAX

HALLAZGOS:
Vía aérea principal permeable. Pequeño nódulo sólido de 2 mm en el segmento medial del lóbulo medio (imagen 65). Escasos elementos de fibrosis cortical en el lobulo inferior derecho por compresión de gruesos osteofitos vertebrales dorsales. Corazón de tamaño normal. Grandes vasos mediastínicos son de trayecto y calibre normales. Algunas calcificaciones parietales en el cayado aórtico. No se observan linfonodos mediastínicos aumentados de tamaño. No se observa derrame pleural. Esqueleto torácico sin evidencias de lesiones destructivas.

IMPRESIÓN:
Pequeño nódulo pulmonar en el lóbulo medio de aspecto indeterminado.